TC de tórax
Descripción de hallazgos: Tráquea y bronquios principales permeables y de calibre normal. No se observa focos de condensación. Mínimo engrosamiento pleuroparenquimatoso posterolateral apical bilateral, inespecífico y sin variaciones. Ha aparecido una tenue opacidad pulmonar focal en vidrio esmerilado redondeada en la língula (imagen 202) de aproximadamente 12 mm. Nódulo sólido con calcificaciones puntiformes excéntricas de 4 mm paracisural izquierdo en el segmento apicoposterior del lóbulo superior y pequeño nódulo calcificado de 2 mm basal anteromedial en el lóbulo inferior izquierdo, benignos, sin cambios desde 2013. No se observa derrame pleural. Grandes vasos mediastínicos de calibre normal, calcificaciones parietales aórticas. Corazón de tamaño normal, no se observa derrame pericárdico. Calcificaciones coronarias. Linfonodos de tamaño normal, algunos calcificados en el hilio y el mediastino a izquierda. Pequeña hernia hiatal por deslizamiento. Sin lesiones óseas de aspecto agresivo. Nódulo hipodenso tiroideo izquierdo de 10 mm, sin cambios.
Impresión diagnóstica: Opacidad pulmonar focal en vidrio esmerilado lingular de reciente aparición, pudiera ser de origen inflamatorio, se sugiere controlar en 6-12 meses. Ateromatosis aortocoronaria. Pequeña hernia hiatal. Nódulo tiroideo izquierdo.